Antecedentes:
Sepsis, daño hepático crónico descompensado, shock hemorrágico por sangrado varieceal. Se compara con tomografía del 24 de junio de 2017.

Hallazgos:
Examen limitado por artefacto de movimiento respiratorio. Vía aérea principal permeable, con secreciones en el bronquio fuente izquierdo. Tubo traqueal a 32 mm de la carina. Las áreas de vidrio esmerilado previamente descritas a actualmente corresponden a focos de condensación peribroncovasculares de distribución parcheada bilaterales, los de mayor tamaño en el lóbulo superior izquierdo. Atelectasia parcial de los lóbulos inferiores. Leve derrame pleural bilateral. Grandes vasos del mediastino permeables. Corazón de tamaño conservado. No se observa derrame pericárdico. No se observa adenopatías mediastínicas. Sonda enteral avanzada a abdomen. Esqueleto torácico sin lesiones infiltrativas. Catéter yugular derecho con extremo distal insinuado en aurícula derecha y catéter central izquierdo con extremo distal en vena innominada.

Impresión diagnóstica:
Focos de condensación bilaterales. Leve derrame pleural bilateral.